Informe de TC de tórax

Descripción de hallazgos:
Árbol traqueo-bronquial principal permeable, con algunas secreciones traqueales bajas. No se identifica focos de condensación. Nódulo sólido de 3 mm en el segmento apical del lóbulo superior derecho. (Imágenes 79). No se observa nódulos sospechosos. No se observa derrame pleural ni pericárdico. Corazón de tamaño normal, con hipertrofia concéntrica de VI. Adelgazamiento apical de la pared del VI, de aspecto secuelar isquémico. Grandes vasos mediastínicos de trayecto y calibre normales, con ateromatosis parcialmente calcificada de la aorta y troncos supraaórticos. Engrosamiento parietal concéntrico de los troncos supraaórticos, desde su emergencia hasta la porción visible del cuello, con mayor compromiso del segmento proximal de las arterias carótida común y subclavia izquierdas, sin alteraciones del tejido adiposo circundante. No se identifica linfonodos aumentados de tamaño en el mediastino. Algunos linfonodos hiliares bilaterales de hasta 8 mm. Adenopatías de hasta 12 mm axilares bilaterales. No se observa la glándula tiroides. Pequeña lesión de bordes escleróticos en el tercio lateral de la sexta costilla derecha, de aspecto no agresivo. Secuelas de fracturas costales derechas.

Impresión diagnóstica:
Adenopatías axilares bilaterales. Engrosamiento parietal de los troncos supraaórticos, que puede ser secuelar post actínico. Hipertrofia y secuelas isquémicas apicales del VI. Ateromatosis aórtica.